Hallazgos: Árbol tráqueo-bronquial principal permeable. Grandes vasos mediastínicos de trayecto normal. El tronco de la arteria pulmonar mide 31mm. Calcificación de arterias coronarias. Bronquiectasias clindricas apicales izquierdas asociado a pequeñas imàgenes quisticas y engrosamiento pleutal de aspecto secuelar. Múltiples nódulos pulmonares bilaterales de hasta 7mm. No se observa derrame pleural. No se observa linfonodos mediastínicos aumentados de tamaño. Corazón de tamaño normal. No hay signos de fractura costal, ni a nivel de columna dorsal ni esternon.
Impresión diagnóstica: Nódulos pulmonares bilaterales de naturaleza indeterminada. Ateromatosis coronaria.